Informe de TC de tórax

Hallazgos:
Árbol traqueo-bronquial principal permeable. Pulmones sin imágenes de condensación. Nódulo pulmonar de 8 mm en el segmento basal lateral del lóbulo inferior derecho (imagen 136). Bandas parenquimatosas bibasales de aspectoresidual. Superficies pleurales y pericardio sin alteraciones. Corazón de tamaño normal. Grandes vasos mediastínicos de trayecto y calibre normales. Linfonodos cervicales inferiores bilaterales y paratraqueales inferiores izquierdos de hasta 15 mm. Esqueleto torácico sin lesiones traumáticas ni infiltrativas evidentes. Reservorio subcutáneo pectoral izquierdo con un catéter con extremo distal en en vena innominada.

Impresión diagnóstica:
Adenopatías cervicales inferiores bilaterales y mediastínicas izquierdas. Nódulo pulmonar derecho de naturaleza indeterminada.